Tomografía computada de tórax

Descripción de hallazgos:
Examen técnicamente adecuado, con buena opacificación de la arteria pulmonar y sus ramas. No se observan defectos de llene en el árbol arterial pulmonar compatibles con trombos. Tronco de la arteria pulmonar de 29 mm de diámetro. Cámaras cardiacas de tamaño conservado, con relación VD/VI < 1. Grandes vasos mediastínicos sin variaciones. Se ha retirado el catéter venoso central. No se observan linfonodos mediastínicos aumentados de tamaño. Árbol traqueo bronquial principal permeable, con algunas secreciones en el bronquio fuente derecho. Engrosamiento bronquial difuso. Pulmones adecuadamente insuflados. Extenso enfisema centrolobulillar. Condensación del segmento posterior del lóbulo superior derecho. Pequeña condensación atelectásica en el segmento medial del lóbulo inferior derecho. Pequeñas atelectasias subsegmentarias bibasales. No se identifican nódulos sospechosos. Sin derrame pleural ni pericárdico. Esqueleto torácico sin lesiones óseas destructivas. Acuñamiento anterior de múltiples cuerpos vertebrales sin cambios significativos. Sonda enteral avanzada al abdomen.

Impresión diagnóstica:
Examen sin evidencias de tromboembolismo pulmonar. Condensación del segmento posterior del lóbulo superior derecho de posible origen inflamatorio - Infeccioso. Atelectasias subsegmentarias bilaterales. Extenso enfisema pulmonar, ateromatosis aortocoronaria y acuñamientos vertebrales dorsolumbares sin variaciones.